Descripción de hallazgos:
Aorta torácica permeable y de calibre conservado. Medidas de la aorta: Segmento Medida (mm) Anillo valvular aórtico 22 Porción sinusal 34 Unión sino-tubular 31 Aorta ascendente 33 Arco aórtico 30 Istmo 29 Aorta descendente 26 Persiste leve engrosamiento parietal, menor que en examen previo, que se extiende desde el arco hasta la aorta descendente previo al hiato diafragmático. Se mantiene engrosamiento del origen de la arteria subclavia izquierda, que es mínima en relación al examen previo. No se reconoce disección ni ulceras aorticas. Ramas supraaórticas de calibre conservado, permeables. Se identifican algunas placas de ateroma calcificadas en arco aórtico y arterias coronarias. Tronco de la arteria pulmonar de 27 mm de diámetro. Corazón de tamaño normal. Pericardio sin alteraciones. Linfonodos paratraqueal inferior derecho de 13 mm. Superficies pleurales lisas. Secreciones en traquea y bronquios principales. No se observa condensación ni nódulos. Atelectasia de aspecto cicatricial del segmento apical y posterior del lóbulo superior derecho, asociado a bronquiectasias quísticas. Atelectasias subsegmentarias bibasales. Fibrosis periosteofítica en el lóbulo inferior derecho. Nódulo subpleural de 4 mm en el segmento ápico-posterior del lóbulo superior izquierdo y nódulo de 6 mm en el segmento basal posterior del lóbulo inferior izquierdo, sin cambios respecto del examen previo. Diverticulosis de colon, sin signos de complicación.

Impresión:
Control hematoma intramural aórtico tipo B de Stanford, con reabsorción casi completa. Atelectasia cicatricial del lóbulo superior derecho. Nódulos pulmonares izquierdos, de naturaleza indeterminada. Adenopatia paratraqueal inferior derecha, inepecífica. Ateroeslerosis aortocoronaria.